Tomografía computada de tórax

Hallazgos:
Tráquea y bronquios permeables, de calibre normal. Pulmones hipoinsuflados. Leve derrame pleural derecho, asociado a atelectasia pasiva del lóbulo inferior. Opacidades de aspecto atelectásico basal izquierdo. No se observan hallazgos sugerentes de condensación neumónica. Corazón de tamaño normal. Calcificaciones parietales aórticas. Vía venosa con extremo en vena cava superior. Linfonodos mediastínicos sin alteraciones.

Impresión diagnóstica:
Leve derrame pleural derecho. Leve condensación de aspecto atelectásico bibasal. Arteriosclerosis aórtica.